Informe de TC de tórax
Antecedentes clínicos: Neoplasia de la ampolla de Vater operada.
Hallazgos: Vía aérea permeable y de calibre normal. Parénquima sin focos de condensación o nódulos sospechosos. Pleura normal. Aorta de trayecto y calibre conservado. Arteria pulmonar de calibre normal. Corazón normal. Linfonodos hiliares y mediastínicos de tamaño normal. Esófago de grosor conservado. Estructura ósea sin lesiones destructivas o infiltrativas.
Impresión: Examen sin evidencias de diseminación intratorácica.